DESCRIPCIÓN DE HALLAZGOS:
Árbol tráqueo-bronquial principal permeable. Grandes vasos mediastínicos de trayecto y calibre normal. Calcificaciones parietales aorticas. Pulmones bien insuflados, sin imágenes de condensación ni nódulos. Enfisema paraseptal del segmento anterior del LSD y segmentos basales posteriores. Patrón reticular subpleural asimétrico y bronquiectasias por traccion, que afecta los segmentos basales laterales y posteriores del LID. No se observa derrame pleural. No se observa linfonodos mediastínicos aumentados de tamaño. Corazón aumentado de tamaño. Calcificaciones de aorta y coronarias.

IMPRESIÓN DIAGNÓSTICA:
Signos de enfermedad pulmonar difusa con patrón de enfisema asociado a fibrosis.